TC DE TÓRAX
HALLAZGOS: Tráquea y bronquios principales permeables. Traqueocele de 22 mm en tercio medio de la tráquea con contenido aéreo, y pequeños bronquioceles de bronquios principales, sin significado patológico. No se identifican condensaciones pulmonares. Pulmón derecho disminuido de volumen a expensas del lóbulo inferior derecho, el cual presenta atelectasias subsegmentarias, placas pleurales calcificadas de hasta 55 mm de extensión y un engrosamiento pleural de 24 x 23 x 60 mm en sus ejes anteroposterior, transverso y cefalocaudal respectivamente, con calcificación circunferencial, y retracción del parénquima circundante. Pericardio fino. Corazón de tamaño normal. Grandes vasos mediastínicos de calibre y trayecto normales. Placas de ateroma calcificadas en aorta. No se identifican linfonodos mediastínicos ni hiliares mayores de 10 mm. Sin lesiones óseas destructivas. Pequeña hernia hiatal por deslizamiento. Ambos riñones con disminución de grosor parenquimatoso, imagen sugerente de una masa renal izquierda de aproximadamente 52 mm. Hernia de la pared abdominal anterolateral derecha parcialmente visualizada en cortes caudales, cubierta por músculos oblicuo externo e interno, presenta contenido adiposo e intestino delgado, sin signos de complicación.
IMPRESIÓN: Disminución de volumen del pulmón derecho, secundario a atelectasias del lóbulo inferior y placas pleurales calcificadas, podría corresponder a secuelas de empiema o pleurodesis. Ateromatosis aórtica. Riñones con signos de daño crónico, imagen de masa renal izquierda. Hernia de la pared abdominal antero lateral derecha parcialmente visualizada, sin signos de complicación.